Informe de TC de tórax
Descripción de hallazgos: Pulmones hipo insuflados. Discreto aumento de la densidad en vidrio esmerilado en los lóbulos inferiores, posiblemente secundario a la hipo insuflación. No se observan nódulos pulmonares. El árbol traqueo bronquial principal se observa permeable. Las estructuras vasculares mediastínicas no presentan alteraciones. Salvo una discreta elongación de los troncos supra aórticos. No se observa linfonodos mediastínicos aumentados de tamaño. Pequeños ganglios hiliares y mediastínicos calcificados. Cámaras cardiacas discretamente aumentada de tamaño. No se observa derrame pleural. No se observa derrame pericárdico. En relación al neuro foramen izquierdo de T2, se observa una formación redondeada de aproximadamente 1,6 cm de diámetro, con densidad líquida,
Impresión: Examen sin evidencias de extensión intra torácica de su enfermedad de base. Ateromatosis aórtica. Imagen compatible con quiste radicular izquierdo a nivel T2.